Hallazgos:
Examen con opacificación límite de la arteria pulmonar y sus ramas, en estas condiciones, no se observa defectos de llene en el árbol arterial pulmonar compatibles con trombos. La evaluación de ramas distales es limitada, particularmente en los lobulos inferiores. El tronco de la arteria pulmonar mide 32 mm de diámetro. Cámaras cardiacas de tamaño conservado, con relación VD/VI < 1. La arteria vertebral izquierda nace directamente desde el arco aórtico, como variante. El resto de los vasos mediastínicos son de trayecto y calibre habitual. Mínima ateromatosis aórtica. Cánulas de ECMO veno-venoso en vena cava superior y en unión de la vena cava inferior con el atrio derecho. Adenopatía paratraqueal superior derecha de 10 mm. Superficies pleurales y pericardio sin alteraciones. Tráquea y bronquios principales permeables. Oclusión completa del bronquio para el lóbulo inferior derecho con secreciones. Tubo traqueal en posición baja, con extremo distal a 14 mm de la carina. Han aumentado en extensión y densidad los múltiples focos de condensación bilaterales, los que actualmente predominan hacia las regiones posteriores, con compromiso completo por condensación - atelectasia del lóbulo inferior derecho y condensación casi completa del lóbulo inferior izquierdo. Nódulo tiroideo izquierdo, sin cambios. Esqueleto torácico sin lesiones de aspecto agresivo. Sonda de alimentación con extremo distal en el fondo gástrico.

Impresión diagnóstica:
Examen sin evidencia de tromboembolia pulmonar. Dilatación del tronco de la arteria pulmonar. Progresión del compromiso pulmonar bilateral, con focos de condensación de mayor densidad y extensión. Resto del estudio sin cambios significativos.